Tomografía computada de tórax

Descripción de hallazgos:
Caja marcapasos en pared torácica superior izquierda, sin colecciones asociadas. Electrodo aurícular en la orejuela derecha, y el ventricular en tercio medio del septo a nivel de ventrículo derecho. Cambios postquirúrgicos de switch arterial. No hay derrames pleural ni pericárdico. Vía aérea central permeable. Pulmones adecuadamente insuflados, sin imágenes de condensación ni nódulos. Cicatrices lineales de aspecto residual en lóbulo superior derecho. No se observa neumotórax ni neumomediastino.

Impresión diagnóstica:
Sin evidencia de complicación de inserción de marcapasos.